Hallazgos:
Árbol traqueo-bronquial principal permeable, algunas secreciones en la tráquea. Pulmones sin imágenes de condensación ni nódulos sospechosos. Tenues opacidades en vidrio esmerilado subpleurales en los lóbulos inferiores que desaparecen casi totalmente en adquisición en prono, persistiendo algunas bandas subpleurales tenues a derecha, inespecíficas. Superficies pleurales y pericardio sin alteraciones. Corazón de tamaño normal. Grandes vasos mediastínicos de trayecto y calibre normales. No se observa linfonodos mediastínicos mayores de 10 mm. Esqueleto torácico sin alteraciones.

Impresión:
Examen sin hallazgos patológicos.